TC DE TÓRAX

HALLAZGOS:
Árbol traqueobronquial principal permeable. Pequeño traqueocele derecho. Tenue vidrio esmerilado en del lóbulo inferior izquierdo, centrolobulillar, de aspecto inflamatorio. Cicatrices parenquimatosas en segmentos posteriores de los lóbulos superiores. No se observan nódulos sospechosos. Superficies pleurales y pericardio sin alteraciones. Corazón de tamaño normal. Prótesis valvular aórtica. Calcificaciones en el anillo de la válvula mitral. Aorta ascendente dilatada, mide 44 mm. Placas calcificadas aorticas. El cayado mide 28 mm y la aorta descendente 31 mm. Tronco pulmonar mide 30 mm. No se observan linfonodos mediastínicos mayores a 10mm. Esqueleto torácico sin lesiones de aspecto infiltrativo. Suturas metálicas esternales Severa dilatación esofágica de hasta 65 mm en su tercio medio, de contenido liquido homogéneo con nivel hidroaereo, asociada a desplazamiento anterior y leve compresión de tráquea posterior, bronquio principal derecho, aurícula izquierda y vena pulmonar inferior derecha. Cambio de calibre en el esófago distal. No se observan evidentes engrosamientos parietales a este nivel.

IMPRESIÓN DIAGNÓSTICA:
Examen sin hallazgos sugerentes de diseminación en el tórax. Acalasia esofágica. Opacidades en vidrio esmerilado en el lóbulo inferior izquierdo aspecto inflamatorio, posiblemente secundario a aspiración Leve dilatación aneurismática de aorta ascendente. Valvulopatía aortica y mitral. Ateromatosis cálcica aortica.